Hallazgos: Árbol tráqueo-bronquial principal permeable. Tronco pulmonar de 35mm. Aorta elongada con calcificaciones parietales. Resto de los vasos mediastínicos de trayecto y calibre normal. Pulmones hipoinsuflados. Patrón reticular irregular con panalización de predominio periférico y en bases. Bronquectasias y bronquioloectasias por tracción en bases y algunas en ápices. Engrosamiento pleural principalmente hacia extremos superiores. Nódulo calcificado de 6mm en segmento apicoposterior del LII; compatible con un granuloma. No se observa derrame pleural. Se observa algunos linfonodos pretraqueales calcificados. No se visualizan adenopatías. Corazón aumentado de tamaño.
Impresión: Examen compatible con un fibrosis pulmonar tipo Neumonia Intersticial Usual (UIP). Los hallazgos en los ápices pueden corresponder también a secuelas granulomatosas.